Descripción de hallazgos: Árbol traqueo-bronquial principal permeable. Escaso enfisema paraseptal. Enfermedad pulmonar difusa caracterizada por reticulo intralobulillar, vidrio esmerilado parchado y bronquiolectasias por tracción. La distribución en el plano axial es central y perfiférica. En el eje craneo caudal hay predominio en lóbulos superiores. Nódulo cavitado periférico de 12 mm en el segmento posterior del LSD (IM 43), otro de 8 mm en el segmento superior del LII (IM 52 ) y segmento superior del LID (IM 58) Nódulo sólido de 5 mm en el segmento superior del LID (IM72) Superficies pleurales y pericardio sin alteraciones. Corazón de tamaño aumentado. Grandes vasos mediastínicos de trayecto normal. El tronco de la arteria pulmonar se encuentra aumentado de diámetro, mide hasta 32 mm. La raíz de la Aorta mide 37 mm. Ateromatosis calcificada del cayado de la Aorta, vasos supraaorticos y arterias coronarias. Algunos linfonodos paratraqueales inferiores derechos e hiliares ipsilaterales aumentados en número. Esqueleto torácico sin lesiones. Catéter subclavio izquierdo con su extremo distal en vena cava superior. Bocio tiroideo.
Impresión diagnóstica: Enfermedad pulmonar difusa fibrosante, con pequeños nódulos cavitados, posiblemente en el contexto de vasculitis Nódulo pulmonar de aspecto indeterminado. Leve dilatación del tronco de la arteria pulmonar. Ateromatosis aórtica Bocio tiroideo